Descripción de hallazgos:
En el parénquima pulmonar se observan múltiples nódulos no calcificados de distintos tamaños distribuidos al azar, el mayor de ellos ubicado en el segmento lateral del lóbulo inferior derecho de 10 mm de diámetro, No se observan focos de condensación ni signos de compromiso intersticial. Grandes vasos de configuración y calibre normal. Corazón de tamaño normal. No se observan linfonodos hiliares o mediastínicos aumentados de tamaño.

Impresión:
Nódulos pulmonares bilaterales compatibles con metástasis.